Tomografía computada de tórax

Hallazgos:
Árbol traqueo-bronquial principal permeable. Pulmones sin imágenes de condensación ni nódulos mayores de 5 mm. Nódulo calcificado lingular, benigno. Engrosamiento pleural apical bilateral. Resto de superficie pleural y pericárdica sin alteraciones. No se observa derrame. Corazón de tamaño normal. Grandes vasos mediastínicos de trayecto y calibre normales. No se observa linfonodos mediastínicos aumentados de tamaño. Alteración difusa de la densidad ósea, con áreas líticas y otras osteoblásticas, con algunas secuelas de fracturas costales a derecha. Reservorio de quimioterapia pectoral izquierdo con extremo distal en vena cava superior. Prótesis mamarias bilaterales, la izquierda de menor volumen.

Impresión:
Múltiples lesiones óseas de aspecto secundario.